Tomografía computada de tórax

Hallazgos:
Árbol tráqueo bronquial principal permeable. Enfisema paraseptal leve en lóbulos superiores. Nódulo pulmonar de 5 mm en segmento basal lateral del lóbulo inferior derecho (imagen 201). Superficies pleurales y pericardio sin alteraciones. Corazón de tamaño conservado. Grandes vasos mediastínicos de trayecto y calibre normales. Calcificaciones en arco aórtico, aorta descendente y coronaria izquierda. No se observaron adenopatías. No se observan lesiones destructivas del esqueleto torácico. Secuelas de fracturas del segundo y tercer arco costales anteriores izquierdos. Hernia diafragmática posterior izquierda con contenido adiposo, sin signos de complicación y pequeña hernia hiatal por deslizamiento.

Impresión:
Pequeño nódulo pulmonar del lóbulo inferior derecho, de naturaleza indeterminada. Enfisema pulmonar. Ateromatosis aortocoronaria. Hernia diafragmática posterior izquierda (Bochdalek) y pequeña hernia hiatal.